TC de tórax
Hallazgos: Árbol traqueo-bronquial principal permeable. Pulmones adecuadamente insuflados, sin imágenes de condensación. Nódulo en la periferia del segmento apical derecho, de 3.5 mm. Superficies pleurales y pericardio sin alteraciones. Corazón de tamaño normal. Grandes vasos mediastínicos de trayecto y calibre normales. No se observan linfonodos mediastínicos aumentados de tamaño. El estudio con ventana ósea no demuestra rasgos de fractura.
Impresión diagnóstica: Examen sin evidencias de una lesión traumática torácica actual. Nódulo pulmonar derecho , de naturaleza indeterminada.